Informe de TC de tórax
Hallazgos: Vía aérea central permeable. Parénquima pulmonar de volumen conservado, no observo nódulos sospechosos ni signos de enfermedad pulmonar intersticial, enfisema leve. Escasas imágenes de impactación mucosa bronquial. La pleura, pericardio sin alteraciones. Corazón y grandes vasos de calibre y trayecto normal, no se demostró adenopatía mediastínica. En el esqueleto torácico no observo lesiones destructivas.
Impresión diagnóstica: Sin evidencia de diseminación torácica.